Tomografía computada de tórax

Hallazgos:
Árbol traqueo bronquial principal permeable, con algunas secreciones traqueo bronquiales. No se observan focos de condensación ni nódulos de carácter sospechoso. Bandas atelectásicas subsegmentarias en la língula y lóbulo inferior derecho. Superficies pleurales del pericardio sin alteraciones. Corazón de tamaño normal. Grandes vasos mediastínicos de calibre y trayecto normales. Placas de ateroma complejas gruesas y de superficie irregularen el arco aórtico, en la aorta descendente , y en el origen de los vasos supraaórticos. Calcificaciones en arterias coronarias. Ganglio mediastínico aumentado de tamaño, de 12 mm, adyacente a la arteria subclavia izquierda. En la región cervical inferior izquierdo también se observa un ganglio aumentado de tamaño, de 9 mm el eje menor. No se observan lesiones óseas destructivas o infiltrativas. Cambios degenerativos en la columna dorsal. Nódulo hipodenso en el lóbulo tiroideo derecho.

Impresión diagnóstica:
Adenopatía mediastínica superior. Ateromatosis aórtica y coronaria.